TC DE TÓRAX

HALLAZGOS:
Cambios posquirúrgicos de cirugía de esófago-gastroanastomosis reciente, El estómago se observa herniado parcialmente a cavidad torácica a través de defecto diafragmático. Por detrás del estómago herniado se observa una pequeña colección con contenido hidroaéreo. En la región subxifoidea se observa la entrada de un tubo de drenaje cuyo extremo distal se sitúa adyacente a la pared anterior del estómago herniado. Otro tubo de drenaje ingresando en el mismo punto asciende a través del hiato esofágico y su extremo distal aparentemente alcanza hasta la cavidad pleural. Leve componente de neumomediastino, sin identificarse colecciones a este nivel. Tráquea y bronquios fuentes de calibre conservado, permeables. No se evidencian linfonodos mediastínicos, hiliares ni axilares mayores de 10 mm. Corazón de tamaño normal. Grandes vasos mediastínicos de calibre conservado. Ateromatosis calcificada aortocoronaria. Derrame pleural bilateral asociado a condensación de ambos lóbulos pulmonares inferiores. Sonda nasoenteral dirigida a abdomen. Línea venosa subclavia derecha, con extremo distal en vena cava superior.

IMPRESIÓN DIAGNÓSTICA:
Hernia diafragmática con paso de estomago hacia cavidad torácica. Colección hidroaérea retrogástrica. Condensación de ambos lobulos inferiores. No es posible precisar si corresponde a focos neumonicos o solo fenómenos de atelectasia pasiva.